Hallazgos:
Cambios postquirúrgicos de lobectomía superior derecha. Tráquea y bronquios principales permeables, con leve engrosamiento difuso de las paredes bronquiales. No se identifica segmentos estenóticos en la tráquea. Bronquiectasias cilíndricas y varicosas en todos los segmentos pulmonares, de predominio a derecha y particularmente en el LM, donde se asocia a atelectasia parcial y cambios de aspecto cicatricial del parénquima pulmonar y bulas de hasta 22 mm. Imágenes de impactación mucosa hipodensas centrales en los bronquios para el lóbulo medio y língula y otras periféricas de distribución difusa. Patrón de atenuación en mosaico bilateral con menor representación de estructuras vasculares en los segmentos menos atenuados. Algunas opacidades centrolobulillares en vidrio esmerilado mal delimitadas en el segmento superior del lóbulo inferior derecho y en mayor medida en el segmento apicoposterior del lóbulo superior izquierdo, principalmente de distribución peribroncovascular. No se observa imágenes de condensación ni nódulos sospechosos en el parénquima visible. Pequeño nódulo calcificado de 3 mm en el segmento ápico posterior del LII, benigno. No se observa derrame pleural. Corazón de tamaño normal. Pericardio sin alteraciones. Grandes vasos mediastínicos de trayecto y calibre normales. No se observa arterias bronquiales mayores de 2 mm. No se observa linfonodos mediastínicos aumentados de tamaño. Discreta deformidad de la pared torácica, con disminución del diámetro anteroposterior del hemitórax derecho, incurvación escoliótica de convexidad derecha de la columna cérvico dorsal y un tilt esternal hacia la derecha, que determina compresión de la vena innominada entre el manubrio esternal y aorta ascendente distal. Pequeñas colaterales venosas en mediastino superior. Fusión parcial de los arcos anteriores de la quinta y sexta costillas a derecha. No se observa lesiones infiltrativas evidentes.

Impresión:
Cambios postquirúrgicos de lobectomía superior derecha. Enfermedad difusa de la vía aérea caracterizada por bronquiectasias bilaterales, cambios inflamatorios de la vía aérea distal y signos de bronquiolitis constrictiva. Deformidad de la pared torácica derecha, según lo descrito.